TC DE TÓRAX
HALLAZGOS: Tráquea permeable. Oclusión por secreciones del bronquio lobar inferior derecho e impactaciones mucosas de la vía aérea distal. Foco de condensación que compromete gran parte del lóbulo inferior derecho. También se observa un foco de relleno alveolar que compromete los segmentos basales posterior y lateral del lóbulo inferior izquierdo. Opacidades en vidrio esmerilado y nódulos de distribución centrolobulillar en el segmento posterior del lóbulo superior derecho, en el lóbulo medio y, en menor medida, en la língula, acompañados de pequeños focos de relleno alveolar. Leve enfisema centrolobulillar. Derrame pleural laminar derecho. Grandes vasos mediastínicos permeables. Aumento de calibre de la aorta ascendente hasta 40 mm. Placas de ateroma calcificadas parietales aórticas. Corazón de tamaño conservado. No se observa derrame pericárdico. Extensas calcificaciones en arterias coronarias. Algunos linfonodos mediastínicos e hiliares menores de 10 mm. Sonda enteral con extremo distal en estómago. Esqueleto torácico sin lesiones infiltrativas. Acentuados cambios degenerativos en columna vertebral y leve disminución de altura cuerpos vertebrales dorsolumbares.
IMPRESIÓN DIAGNÓSTICA: Hallazgos compatibles con neumonia de lóbulos inferiores, mayor a derecha con signos de obstrucción bronquial por secreciones y signos de bronquiolitis infecciosa bilateral. Derrame pleural laminar derecho. Ateromatosis aortocoronaria. Dilatación de aorta ascendente. Mínimo enfisema pulmonar.